TC de tórax
Hallazgos: Tronco de la arteria pulmonar adecuadamente contrastado y permeable, mide aprox 29 mm. No se observan defectos de llene sugerentes de trombos en sus ramas principales ni segmentarias. Corazón de tamaño normal, sin trombos intracavitarios. Árbol traqueobronquial principal permeable. Grandes vasos mediastínicos de trayecto y calibre normal. Condensación del lóbulo inferior izquierdo asociada a moderado derrame pleural. Banda atelectásica basal derecha. No se observa linfonodos mediastínicos aumentados de tamaño. Hernia hiatal por deslizamiento. Ateromatosis aorta descendente.
Impresión: Examen negativo para TEP. Hernia hiatal. Ateromatosis aórtica.